Informe de TC de tórax
Hallazgos: Se compara con TAC previo del 20.04.2009. Persiste la gruesa banda parenquimatosa de aspecto atelectásico en el lóbulo superior izquierdo. Fina banda atelectasica en el segmento anterior del lobulo superior derecho. Los dos nódulos del segmento basal lateral del lóbulo inferior izquierdo han disminuido discretamente de tamaño, miden aproximadamente 6 mm de diámetro. No se han agregado nuevos nódulos pulmonares. El árbol tráqueo bronquial principal se observa permeable. Placas calcificadas en las paredes aórticas. Calcificaciones parietales aórticas y en arterias coronarias. No se observa linfonodos mediastínicos aumentados de tamaño.